Tomografía computada de tórax
Hallazgos: Examen técnicamente adecuado, con buena opacificación de la arteria pulmonar y sus ramas. No se observan defectos de llene en el árbol arterial pulmonar compatibles con trombos. Tronco de la arteria pulmonar dilatado, mide 34 mm de diámetro. Cámaras cardiacas de tamaño conservado, con relación VD/VI < 1. Ateromatosis mixta de la aorta y troncos supraaorticos. Como variante anatómica se observa una arteria subclavia derecha aberrante, con trayecto retroesofágico. Linfonodos mediastínicos de tamaño normal, algunos de ellos calcificados. Superficies pleurales y pericardio sin alteraciones. Árbol traqueo-bronquial principal permeable. No se observan imágenes de condensación. Nódulo sólido de 8 mm en el segmento lateral del lóbulo medio. Se observan otros nódulos sólidos pulmonares, todos menores de 4 mm. Cambios degenerativos en columna dorsal. Incidentalmente, se identifica riñón izquierdo de menor tamaño y grosor parenquimatoso.
Impresión diagnóstica: Examen sin evidencias de tromboembolismo pulmonar. Dilatación del tronco de la arteria pulmonar, puede estar en contexto de hipertensión pulmonar. Atrofia renal izquierda. Ateromatosis aortica.